HALLAZGOS:
Árbol traqueo-bronquial principal permeable. Pulmones adecuadamente insuflados, sin imágenes de condensación ni nódulos sospechosos. Superficies pleurales y pericardio sin alteraciones. Corazón de tamaño normal. Grandes vasos mediastínicos de trayecto y calibre normales. No se observan linfonodos mediastínicos aumentados de tamaño. Fracturas en uniones costo-vertebrales y arcos posteriores de T10 y T11 a izquierda. Fractura no desplazada costal derecha a nivel lateral en T9, minima.

IMPRESIÓN:
Fracturas en uniones costo-vertebrales y arcos posteriores de T10 y T11 a izquierda. Fractura no desplazada costal derecha a nivel lateral en T9, minima.